Informe de TC de tórax

Hallazgos:
Árbol traqueo-bronquial principal permeable. No se observan imágenes de condensación. Los nódulos pulmonares sólidos conocidos, uno de 3 mm y dos de 4 mm todos en el lóbulo superior izquierdo, sin variaciones en comparación con estudio previo (imágenes 133 y 154 respectivamente). No han aparecido nódulos. Leve enfisema paraseptal y centroacinar de predominio en lóbulos superiores, sin cambios. Superficies pleurales y pericardio sin alteraciones. Grandes vasos mediastínicos de calibre y trayecto conservados. Corazón de tamaño normal. No se observa adenopatías mediastínicas. Esqueleto torácico sin lesiones óseas traumáticas ni infiltrativas. Reservorio de quimioterapia subcutáneo pectoral derecho, con extremo distal de catéter en vena cava superior.

Impresión diagnóstica:
Pequeños nódulos pulmonares izquierdos, estables. Enfisema pulmonar.